TC de tórax

Hallazgos:
Árbol traqueo-bronquial principal permeable. Múltiples focos de vidrio esmerilado bilaterales en todos los lóbulos, de predominio periférico, algunos de ellos condensantes, mayor a derecha. No se identifican nódulos sospechosos. Superficies pleurales y pericardio sin alteraciones. Corazón de tamaño normal. Grandes vasos mediastínicos de trayecto y calibre normales. Adenopatía paratraqueal inferior derecha de 10 mm. Esqueleto torácico sin lesiones de aspecto agresivo. Nódulo hipodenso tiroideo a derecha de 5 mm.

Impresión:
Compromiso parenquimatoso pulmonar bilateral multifocal altamente sugerentes de neumopatía COVID 19. Adenopatía mediastínica, inespecífica. Nódulo tiroideo.